TOMOGRAFÍA COMPUTADA DE TÓRAX
HALLAZGOS: Árbol traqueo-bronquial permeable. Opacidades en vidrio esmerilado nodulares, subpleurales e imágenes quísticas de paredes finas, aisladas, sin cambios significativos. No observo opacidades pulmonares nuevas, en especial no se evidencia panalización. El nódulo subsólido ubicado en el segmento basal posterior de LII, mide 9 mm, sin cambios. Persiste atelectasia subsegmentaria en la língula. Superficies pleurales y pericardio sin alteraciones. Corazón de tamaño normal. Grandes vasos mediastínicos de calibre y trayecto normales. Ateromatosis cálcica de la aorta y arterias coronarias. No se observan linfonodos aumentados de tamaño. Espondilosis dorsal. Esqueleto torácico sin lesiones traumáticas ni destructivas. IMPESION: Quistes pulmonares aislados, nódulo sub sólido del lóbulo inferior izquierdo sin cambios significativos respecto a estudio previo. Ateromatosis aórtica y coronaria.